Hallazgos:
Árbol traqueo-bronquial principal permeable. No se observa imágenes de condensación. Leve enfisema pulmonar paraseptal. Micronódulos pulmonares bilaterales que comprometen las superficies pleurales con discreto predominio superior. Algunos nódulos sólidos pulmonares bilaterales no mayores de 5 mm. Leve engrosamiento septal focal en el parénquima adyacente al hilio izquierdo. No se observa derrame pleural ni pericárdico. Corazón de tamaño normal. Grandes vasos mediastínicos de calibre y trayecto normales. Placas de ateroma calcificadas aortocoronarias. Adenopatías mediastínicas, hiliares y retrocrurales, la de mayor tamaño mide 17 mm de diámetro menor en el grupo subcarinal. Leve estenosis del bronquio para segmento lingular superior, secundario a adenopatías hiliares izquierdas. Esqueleto torácico sin lesiones traumáticas ni infiltrativas.

Impresión diagnóstica:
Patrón micronodular perilinfático pulmonar bilateral y adenopatías mediastínicas e hiliares, que pueden estar en contexto de enfermedad granulomatosa o metastásica. Pequeños nódulos pulmonares bilaterales de naturaleza indeterminada. Leve enfisema pulmonar. Ateromatosis aortocoronaria.